TC de tórax
Descripción de hallazgos: Árbol tráqueo-bronquial principal permeable. Grandes vasos mediastínicos de trayecto y calibre normal. Arterias bronquiales de pequeño calibre. Pulmones bien insuflados, en el lóbulo inferior izquierdo y língula se observan múltiples opacidades centrolobulillares en vidrio esmerilado. Se observan dos nódulos con densidad de partes blandas de 3 mm en el segmento lateral del lóbulo medio derecho y língula de aspecto inespecífico. No se observa derrame pleural. No se observa linfonodos mediastínicos aumentados de tamaño. Corazón de tamaño normal.
Impresión diagnóstica: Los hallazgos descritos pudieran corresponder a hemorragia alveolar izquierda como primera posibilidad.